Tomografía computada de tórax

Descripción de hallazgos:
Examen técnicamente adecuado, con opacificación apropiada de la arteria pulmonar y sus ramas. Defectos de llenado oclusivos segmentarios anterior del lóbulo superior, y basal medial derecho, basal lateral izquierdo y defectos de llenado suboclusivos centrales segmentarios basales lateral y posterior derechos con extensión a ramas subsegmentarias, compatibles con trombo agudo. Tronco de la arteria pulmonar mide 33 mm de diámetro. Dilatación de cámaras cardiacas derechas y aurícula izquierda. Relación VD/VI < 1. Ateromatosis coronaria. Derrame pericárdico de leve cuantía. Aorta y vena cava superior de calibre normal. Ateromatosis aórtica y de troncos arteriales supraórticos. No se observa reflujo del medio de contraste hacia las venas hepáticas. Tubo traqueal bien posicionado. Árbol traqueo-bronquial principal permeable. Opacidades pulmonares difusas, posiblemente secundarias a hipoinsuflación. Derrame pleural bilateral de leve cuantía, mayor a izquierda, atelectasia pasiva basal consecutiva. No se observan linfonodos mediastínicos aumentados de tamaño. Esqueleto torácico sin lesiones de aspecto agresivo. Cambios degenerativos de la columna dorsal. Vía venosa central derecha con extremo en aurícula derecha. Párrafo sonda de alimentación con extremo dirigido hacia abdomen. La imagen de abdomen superior muestran ascitis perihepática y periesplénica.

Impresión diagnóstica:
Tromboembolismo pulmonar, signos de sobrecarga derecha. Signos de hipertensión pulmonar. Cardiomegalia. Derrame pleural bilateral y pericárdico de leve cuantía. Ateromatosis aortocoronaria y supraórtica